Descripción de hallazgos:
Pequeño nódulo en el lóbulo superior derecho sin cambios con respecto a TAC previo. El nódulo de la língula ya no es visible. No han aparecido nuevos nódulos pulmonares. Finas imágenes lineales de aspecto residual en el segmento posterior del lóbulo superior derecho. El árbol traqueo bronquial principal se observa permeable. Las estructuras vasculares mediastínicas no presentan alteraciones. Remanente tímico anterior. Cámaras cardiacas de tamaño normal.